Tomografía computada de tórax
Hallazgos: CVC con su extremo distal en vena cava superior. Sonda enteral en abdomen. Árbol tráqueo-bronquial principal permeable. Grandes vasos mediastínicos de trayecto y calibre normal. Las imágenes de condensación que afectan al pulmón derecho han disminuido levemente al comparar con estudio anterior. Las áreas en vidrio esmerilado del lóbulo superior son de menor cuantía que en examen previo. Los focos de condensación, descritos en los segmentos apicoposterior del LSI y segmento superior y basal posterior del LII, asociada a áreas de vidrio esmerilado, han desaparecido. Persiste derrame pleural izquierdo asociado a atelectasia pasiva de segmentos basales del lóbulo inferior izquierdo, de menor cuantía que en examen previo. La densidad del derrame varía entre 20 y 50 UH y puede corresponder a sangre en la cavidad pleural. El aumento de volumen descrito en relación a la mamaria interna izquierda se presenta de menor tamaño. Se observa un aumento del tamaño de los linfonodos para aórticos y mediastínicos Corazón de tamaño normal. Nódulo tiroideo izquierdo de 16 mm.
Impresión: Persistencia, aunque de menor cuantía de los focos de condensación y opacidades en vidrio esmerilado descritos en exámenes anteriores. Derrame pleural izquierdo moderado con signos sugerentes de sangramiento pleural.